Informe de TC de tórax

Hallazgos:
Vía aérea principal permeable, persisten sin cambios los divertículos traqueales posterolaterales derechos. No han aparecido nódulos sospechosos No se identifica focos de condensación. Superficies pleurales y pericardio sin alteraciones. No se observan adenopatías hiliares ni mediastínicas. Grandes vasos mediastínicos de trayecto calibre normal. Corazón de tamaño normal. Persiste sin cambios de tamaño el tejido tímico en mediastino anterior, sugerente hiperplasia tímica. No ha aparecido lesiones óseas destructivas ni traumáticas en el estudio torácico. Glándula tiroides levemente aumentada de tamaño de forma difusa.

Impresión diagnóstica:
Sin evidencia de diseminación.